TC de tórax

Hallazgos:
Vía aérea principal permeable. No se observa foco de condensación. Persiste pequeño nodulo pulmonar en segmento superior de lóbulo inferior derecho, sin cambios y algunos nódulos calcificados bilaterales menores de 3 mm, sin cambios. No se observa derrame pleural. Grandes vasos mediastínicos de calibre y trayecto normales. Corazón de tamaño normal. Linfonodos mediastínicos de tamaño normal.

Impresión:
Pequeño nódulo pulmonar del lóbulo inferior derecho estable en tamaño.